Informe de TC de tórax

Hallazgos:
Árbol traqueobronquial permeable. Material mucoso intraluminal modificable al prono. Escasas imágenes de enfisema. Numerosos nódulos pulmonares bilaterales de distintos tamaños, la mayoría de ellos calcificados, que varían entre 3 y 8 mm. El mayor de ellos se ubica en el lóbulo inferior derecho, no calcificado (imagen 263). En el lado izquierdo se observa un nódulo de 7 mm (imagen 192), no calcificado. No se observan focos de condensación. Leve engrosamiento pleuro parenquimatoso apical de bilateral. Bandas atelectásicas subsegmentarias basales izquierdas y lingular inferior. Corazón de tamaño normal. Placas calcificadas coronarias. Pericardio sin alteraciones. Grandes vasos mediastínicos de trayecto calibre normal. Placas de ateromatosis aortica. Prominencia de venas yugulares. No se observan linfonodos mediastínicos ni hiliares aumentados de tamaño. Esófago distendido de contenido hidroaéreo, sin lesiones evidentes. Tiroides aumentada de tamaño, mide 9 mm en el itsmo. Esqueleto torácico sin lesiones de aspecto infiltrativo. Calcificación del ligamento longitudinal anterior.

Impresión diagnóstica:
Nódulos pulmonares inespecíficos. Numerosos granulomas calcificados bilaterales sin significado patológico actual. Ateromatosis coronaria calcifica y aórtica mixta. Bocio.